TC DE TÓRAX
HALLAZGOS: Tráquea y bronquios principales permeables. Leve engrosamiento bronquial bilateral. Múltiples nódulos centrolobulillares en vidrio esmerilado, de predominio en lóbulos superiores. No se observan focos de condensación Pequeño nódulo pulmonar calcificado en segmento superior del lóbulo inferior izquierdo, benigno. No se observan nódulos pulmonares mayores de 5 mm. Pleura y pericardio sin alteraciones. Grandes vasos mediastínicos trayecto y calibre normales. Corazón de tamaño normal. No se observan linfonodos mediastínicos ni hiliares aumentados de tamaño. No se identifican lesiones óseas traumáticas ni de aspecto agresivo.
IMPRESIÓN: Hallazgos sugerentes de bronquiolitis respiratoria asociada a tabaco.